TC DE TÓRAX
HALLAZGOS: Árbol traqueo-bronquial principal permeable. Opacidades reticulares periféricas subpleurales de predominio en lóbulos inferiores sin progresión respecto a estudio previo, asociado a algunas bronquiolectasias por tracción. Sin panal. Opacidad focal mixta en segmento anterior del LSI de 18 mm, sin cambios. Leve enfisema paraseptal de predominio en lóbulos superiores. No se observan imágenes de condensación pulmonar, ni nódulos sospechosos de malignidad. Nódulo poligonal en relación a la cisura menor de 7.3 mm, sin cambios respecto a estudio previo. Superficies pleurales y pericardio sin alteraciones. Corazón de tamaño normal. Grandes vasos mediastínicos de calibre y trayecto conservados. Algunas placas calcificadas en el arco aórtico. No se observan adenopatías mediastínicas. Esqueleto torácico sin lesiones traumáticas infiltrativas evidentes puntos cambios degenerativos de columna dorsolumbar.
IMPRESIÓN: Signos tomográficos de enfermedad intersticial difusa fibrosa, con patrón indeterminado para UIP, sin progresión respecto a estudio previo. Opacidad focal mixta en el segmento anterior del LSD, sin cambios. Leve enfisema pulmonar. Ateromatosis aórtica.